TOMOGRAFÍA COMPUTADA DE TÓRAX
HALLAZGOS: Vía aérea principal permeable. No se observa focos de condensación ni nódulos sospechosos. Mínimo enfisema centrolobulillar. Superficies pleurales lisas. No se observa derrame pleural. Corazón de tamaño normal. No se observa adenopatías mediastínicas. Grandes vasos del mediastino de calibre normal, permeables. Secuelas de fractura de las costillas 11 y 12 a izquierda.
IMPRESIÓN: Mínimo enfisema pulmonar.